Hallazgos: Vía aérea central permeable. Ha disminuido en densidad y extensión el vidrio esmerilado y las condensaciones peribroncovasculares que comprometen todos los lóbulos pulmonares. Aparición de nuevos focos de condensación peribroncovasculares en los ápices y un foco periférico en segmento anterior del lóbulo superior derecho.. No se identifican nódulos de aspecto sospechoso, derrame pleural ni neumotórax. Corazón de tamaño normal, sin derrame pericárdico. Tronco de la arteria pulmonar algo dilatado, de 31 mm. Resto de los grandes vasos mediastinicos de calibre normal. No se observan linfonodos mayores de 10 mm. Esqueleto torácico sin lesiones de aspecto agresivo.
Impresión diagnóstica: Nuevos focos de condensación en lóbulos superiores. Disminución significativa del resto del compromiso pulmonar.